Informe de TC de tórax

Descripción de hallazgos:
El nódulo del segmento posterior del segmento ápico-posterior del lóbulo superior izquierdo mide 11,6 mm, lo que representa un significativo aumento de tamaño respecto al control precedente. Nódulo parcialmente calcificado de 3 mm en segmento anterior de este mismo lóbulo no ha variado significativamente y mide 3 mm. En el mediastino no se observan adenopatías, la aorta y la arteria pulmonar son de calibre normal, y extensas calcificaciones aórticas y de las arterias coronarias que no han variado en forma significativa. No se observa derrame pleural. No se observa neumotórax.

Impresión:
Aumento de tamaño del nódulo pulmonar del lóbulo superior izquierdo. Ateromatosis calcificada aórtica y coronaria.